Hallazgos:
Árbol traqueo-bronquial principal permeable. Pulmones sin imágenes de condensación ni nódulos mayores de 5 mm. Opacidades pulmonares basales posteriores, de aspecto hipoventilatorio. Superficies pleurales y pericardio sin alteraciones. Corazón de tamaño normal. Grandes vasos mediastínicos de trayecto y calibre normales. Leve ateromatosis calcificada aórtica y de troncos supraaórticos. No hay imágenes que sugieran disección. No se observan linfonodos mediastínicos aumentados de tamaño. Esqueleto torácico sin lesiones destructivas ni infiltrativas evidentes. Cambios degenerativos vertebrales dorsales multisegmentarios con osificación de ligamento longitudinal común anterior. Cicatrices renales izquierdas e imágenes quísticas renales corticales derechas de hasta 79 mm. Hernia hiatal con contenido adiposo. Dispositivo marcapasos pectoral izquierdo con cables cuyo extremos distales se encuentran en aurícula y ventrículo derechos.

Impresión:
Examen sin evidencias de disección aórtica. Leve ateromatosis aórtica y de troncos supraaórticos Opacidades pulmonares basales bilaterales, que pueden estar en contexto de hipoventilación.